Hallazgos:
Se obtiene una adecuada opacificación de la arteria pulmonar y sus ramas. Tronco de la arteria pulmonar de calibre normal (2.8 cm). No se observan imágenes endoluminales sugerentes de trombos. Árbol tráqueo bronquial permeable. Pulmones bien insuflados. No se observan zonas de condensación. No se observa derrame pleural. Corazón de tamaño normal. No se observa derrame pericárdico. Se observa una fina banda atelectásica del segmento superior, del lóbulo inferior derecho. No observo linfonodos mediastínicos mayores a10 mm. En la tiroides en el lóbulo izquierdo se observa un nódulo de 21 mm de diámetro mayor. Importante ascenso de la cupula frenica derecha secundaria a ascitis-

Impresión diagnóstica:
Examen negativo para trombo embolismo pulmonar. Nódulo tiroideo izquierdo que se puede estudiar en forma dirigida con ecografía.